Informe de TC de tórax
Hallazgos: Foco de condensación en segmentos basales del lóbulo inferior izquierdo. En el segmento superior del lóbulo inferior izquierdo se observan pequeñas opacidades nodulares centrolobulillares con configuración de árbol en brote. Tenues opacidades en vidrio esmerilado de distribución parcheada, posiblemente por hipoinsuflación. Tráquea y bronquios principales permeables. Obstrucción distal de algunos bronquios subsegmentarios para los segmentos basales del lóbulo inferior izquierdo, posiblemente secundario al foco de condensación. No se observan nódulos pulmonares sospechosos mayores de 5 mm. Nódulo pulmonar poligonal adosado de 6 mm en el lóbulo superior derecho (imagen 130), que impresiona corresponder a un linfonodo intrapulmonar. Grandes vasos mediastínicos de calibre y trayecto normales. Placas de ateroma calcificado en el arco de la aorta y en arteria subclavia izquierda. Corazón de tamaño normal. Calcificaciones en vasos coronarios. No se observa derrame pleural significativo. Pericardio sin alteraciones. Se observan algunas adenopatías subcarinales y paratraqueales inferiores de hasta 10 mm, así como la presencia de algunos linfonodos hiliares izquierdos prominentes, posiblemente reactivos. Esqueleto torácico sin lesiones de aspecto traumático ni destructivos.
Impresión diagnóstica: Foco de condensación en segmentos basales del lóbulo inferior izquierdo. Las opacidades nodulares centrolobulillares en el segmento superior del lóbulo inferior izquierdo también impresionan estar en contexto del cuadro infeccioso - inflamatorio. Ateromatosis aortocoronaria y de vasos supraaórticos.